TC de tórax

Hallazgos:
Vía aérea principal permeables. No se observa focos de condensación. Tenues opacidades en vidrio esmerilado, mal definidas, peribroncovasculares y perihiliares en los segmentos basal lateral del lóbulo inferior derecho (imagen 207), anterior del lóbulo superior derecho (imagen 161), posterior del lóbulo superior derecho (imagen 151) y língula (imagen 205). Atelectasias subsegmentarias basales izquierdas y en lóbulo medio. Superficies pleurales y pericardio sin alteraciones. Corazón de tamaño normal. Grandes vasos mediastínicos de trayecto y calibre normal. El tronco de la arteria pulmonar mide 32 mm de diámetro. Pequeñas placas de ateroma calcificadas en el arco aórtico. Linfonodos mediastínicos de tamaño normal. No se observa adenopatías axilares. Pequeño linfonodo hiliar izquierdo de 7 mm. No observo lesiones óseas traumáticas ni destructivas en el esqueleto óseo visualizado.

Impresión:
Tenues opacidades en vidrio esmerilado bilaterales, que puede ser de origen inflamatorio o neoplásico. Se sugiere controlar en 3 meses. Dilatación del tronco de la arteria pulmonar.